Hallazgos:
Árbol traqueo-bronquial principal permeable. Pulmones parcialmente insuflados, sin imágenes de condensación ni nódulos. Bandas atelectasicas subsegmenatarias bibasales asociado a opacidad en vidrio esmerilado, de predomino a izquierda, posiblemente por hipoinsuflación pulmonar. Enfisema centrolobulillar y paraseptal, de predominio hacia los lóbulos superiores. Superficies pleurales y pericardio sin alteraciones. Corazón aumentado de tamaño. Grandes vasos mediastínicos de trayecto y calibre normales. Ateromatosis parietal calcica del arco y aorta descendente. No se observan linfonodos mediastínicos aumentados de tamaño. Esqueleto torácico sin lesiones. Incidentalmente se observan dos nódulos tiroroideos hipodensos a izquierda, de hasta 9 mm.

Impresión diagnóstica:
Atelectasia de los segmentos posterior y lateral del LII. Enfisema centrolobulillar y paraseptal Cardiomegalia. Ateromatosis parietal calcica del arco y aorta descendente. Nódulos tiroideos izquierdos, que se sugiere evaluar en forma dirigida.